Informe de TC de tórax

Hallazgos:
Vía aérea central permeable. No se observa imágenes de condensación ni nódulos pulmonares. No se observa derrame pleural ni neumotórax. Grandes vasos mediastínicos de trayecto y calibre normales. Corazón de tamaño normal. No se observa derrame pericárdico. No se observa linfonodos mediastínicos aumentados de tamaño.

Impresión diagnóstica:
Examen sin evidencias de diseminación intratorácica de enfermedad de base.